Tomografía computada de tórax
Hallazgos: La raíz aórtica es de calibre normal, presentando diámetros aproximados de 20 mm, el anillo, 30 mm los senos de Valsalva, 26 mm la unión senotubular, y 37 mm la aorta ascendente. El arco aórtico se observa moderadamente dilatado, mide 4.3 cm el arco proximal, 4.5 cm en el tercio medio, y 3 cm en el tercio distal. A nivel del istmo aórtico se inicia un rasgo de disección, el cual se extiende comprometiendo la aorta abdominal y el origen de la iliaca izquierda. Hay una pequeña extensión proximal de la disección, comprometiendo el arco sólo a nivel de la emergencia de la subclavia izquierda, a modo de un hematoma mural a este nivel. Los troncos supra aórticos presentan ramificación convencional, sin evidencias de disección ni hematoma mural. Arterias coronarias de emergencia habitual, presencia de un stent en la descendente anterior. La arteria mesentérica superior y tronco celíaco, al igual que ambas arterias renales nacen del lumen verdadero. No se observa trombos significativa del falto lumen. Arteria pulmonar de calibre normal, permeable. Condensación atelectásica de los lóbulos inferiores, derrame pleural laminar a derecha y leve a izquierda. Pulmones parcialmente insuflados, sin imagen de condensación. En fase portal no se observan signos de hipoperfusión del hígado, el bazo, ni los riñones. Esteatosis hepática difusa. No hay líquido libre intraabdominal.
Impresión: Disección aórtica tipo B, con mínima extensión proximal al arco distal, en forma de un hematoma mural a nivel de la emergencia de la subclavia izquierda. No observo compromiso de la aorta ascendente. Moderada dilatación del arco aortico en su segmento proximal. Cardiopatía coronaria tratada con angioplastia. Derrame pleural bilateral mayor a izquierda , condensación atelectásica asociada. Esteatosis hepática difusa.